Descripción de hallazgos:
Árbol tráqueo-bronquial principal permeable. Grandes vasos mediastínicos de trayecto y calibre normal. Calcificaciones parietales de la carótida izquierda. Pulmones bien insuflados, sin imágenes de condensación. Dos pequeños nódulos calcificados. Nódulo ubicado en el segmento anterior del LSD de 3 mm de aspecto benigno. Nódulo de 2 mm en el segmento basal posterior de LID No se observa derrame pleural. No se observa linfonodos mediastínicos aumentados de tamaño. Corazón de tamaño normal.

Impresión:
Ateromatosis calcica de la coronaria izquierda. /addendum 3-Apr-13 Addendum creado por [NOMBRE] Addendum: Se corrige error tipográfico en la descripción donde dice carótida izquierda debe decir coronaria izquierda. La impresión tomográfica no presenta errores.